Informe de TC de tórax
Descripción de hallazgos: Árbol tráqueo-bronquial principal permeable. Grandes vasos mediastínicos de trayecto y calibre normales. Han desaparecido las densidades pulmonares presentes en exámenes previos. Nódulo de 4 mm en el segmento basal lateral del LII, sin cambios. Pequeños quistes pulmonares en el segmento apical del LID y lingular superior de hasta 14 mm, sin cambios. No se observa derrame pleural. Linfonodos mediastínicos de tamaño normal. Corazón de tamaño normal. Ateromatosis calcica aortica.
Impresión: Nódulo de naturaleza indeterminada en lóbulo inferior izquierdo sin cambios. Ateromatosis cálcica aórtica.